Hallazgos: Árbol traqueo-bronquial principal permeable. Retículo intralobulillar de predominio periférico con bronquiectasias por tracción con gradiente craneo caudal. Areas de vidrio esmerilado con distribución en mosaico. No se identifica nódulos ni imágenes de condensación. Superficies pleurales y pericardio sin alteraciones. Corazón de tamaño normal. Tronco la arteria pulmonar aumentada de calibre, mide 33 mm superando el diámetro de la aorta. El resto de los grandes vasos mediastínicos son de trayecto y calibre conservado. Ateromatosis cálcica de la aorta descendente . Adenopatías paracardíacas de 6 y 15 mm la mayor parcialmente calcificadas. El resto de los linfonodos mediastínicos son de tamaño conservado. Cambios degenerativos de la columna vertebral asociado a fractura de los cuerpos vertebrales T5 y T11 con acuñamiento anterior de este último. Hernia de la pared abdominal anterior.
Impresión: Enfermedad pulmonar difusa fibrosante con patron sugerente de diagnostico alternativo a UIP. Considerar neumonitis por hipersensibilidad en el diagnostico diferencial.